Descripción de hallazgos:
Aorta y arteria pulmonar permeables, de calibre normal. Ateromatosis cálcica aórtica a nivel del arco. Corazón de tamaño normal. Derrame pericárdico laminar. No se observan adenopatías mediastínicas. Tráquea y bronquios principales permeables. Derrame pleural bilateral de moderada cuantía, mayor a derecha, asociado a atelectasia basal derecha que compromete el segmento superior, basal posterior lateral y medial del lóbulo inferior, con calcificaciones de la pleura visceral. El derrame pleural presenta una disposición habitual, sin engrosamiento ni realce de la pleura adyacente.

Impresión:
Derrame pleural moderado bilateral, sin signos de complicación asociado a atelectasias segmentarias basales derecha y subsegmentaria izquierdas.